Descripción de hallazgos: Traqueostomizado. Traquea y bronquios principales permeables, con secreciones a nivel del bronquio intermedio y tráquea. Numerosos nódulos bilaterales de contornos mal delimitados y heterogénos, la mayoría de ellos peribronquiales, algunos pseudocavitados, de hasta 12 mm. Pequeños nódulos que impresionan centrolobulillares, algunos de los cuales presentan morfología en árbol en brote. Condensación y atelectasia parcial de segmentos basales del lóbulo inferior derecho. Bandas atelectásicas en lóbulo medio y lóbulo inferior izquierdo. Signos de atrapamiento aéreo y enfisema centrolobulillar, mayor en la base izquierda, presente en estudio anterior. Derrame pleural laminar a derecha. Corazón de tamaño normal, pericardio sin cambios. Aumento de calibre de la aorta ascendente, mide 41 mm, sin cambios. Placas ateromatosas calcificadas aortocoronarias y de grandes vasos mediastínicos. Adenopatías paratraqueales derechas e inferiores e hiliares derechas de hasta 12 mm. Dilatación de la vía biliar intra y extrahepática, mide 10 mm a nivel del colédoco.
Impresión diagnóstica: Múltiples nódulos bilaterales y signos de bronquiolitis bilateral, de probable origen inflamatorio - infeccioso. Atelectasia parcial y condensación del lóbulo inferior derecho. Derrame pleural laminar a derecha. Adenopatías mediastínicas e hiliares, con mayor probabilidad reactivas. Resto del estudio sin cambios.